Informe de TC de tórax
Hallazgos: Árbol tráqueo-bronquial principal permeable. Esófago distendido con engrosamiento parietal difuso de hasta 7 mm. Grandes vasos mediastínicos de trayecto y calibre normal. Pulmones bien insuflados, con patrón de vidrio esmerilado bilateral, parcheado sin predominio craneo caudal ni en el plano axial, asociado con áreas de engrosamiento septal bibasal. No hay evidencia de fibrosis. No se observa derrame pleural. No se observa linfonodos mediastínicos aumentados de tamaño. Corazón de tamaño normal.
Impresión diagnóstica: Enfermedad pulmonar difusa con predominio del patrón vidrio esmerilado, compatible con sospecha clínica de neumonía por P. jiroveci. En el diagnostico diferencial considerar Neumonía viral.